TOMOGRAFÍA COMPUTADA DE TÓRAX

ANTECEDENTES:
Hernia hiatal gigante complicada? ¿Malrotación? ¿Volvulada? Cirugía fracasada en 2010.

DESCRIPCIÓN DE HALLAZGOS:
Árbol traqueo-bronquial principal permeable. Patrón reticular subpleural, con gradiente ápico - basal bilateral asociado a algunas bronquiectasias por tracción en las bases pulmonares. No se observa panalización. Atelectasias subsegmentarias lineales bibasales. Pequeños nódulos calcificados izquierdos, benignos (imagen 79, 112, 159, 237). Nódulos pulmonares subpleurales de 4 mm en el segmento superior del lóbulo inferior derecho y en segmento lateral del lóbulo medio (imágenes 152 y 189 respectivamente). No se identifica derrame pleural ni pericárdico. Aurícula y ventrículo izquierdos aumentados de tamaño. Calcificaciones del anillo mitral. Grandes vasos mediastínicos de trayecto y calibre normales. Leve ateromatosis aortocoronaria y de vasos supraaórticos. No se observa linfonodos mediastínicos mayores de 10 mm. Esqueleto torácico sin lesiones traumáticas ni destructivas. Gran hernia hiatal, con defecto diafragmático de aproximadamente 8,5 cm, con ascenso de la unión gastroesofágica, fondo y parte del cuerpo gástrico hacia el tórax, asociado a dilatación del esófago hacia proximal. No se observa signos de vólvulo gástrico. También hay ascenso del ángulo esplénico del colon al tórax.

IMPRESIÓN DIAGNÓSTICA:
Gran hernia hiatal según lo descrito, con estómago y asas de colon ascendidos al tórax. Signos de enfermedad pulmonar intersticial con elementos de fibrosis, con patrón de probable UIP. Nódulos pulmonares subpleurales, de naturaleza indeterminada. Cardiomegalia a expensas de las cámaras izquierdas. Ateromatosis aortocoronaria y de vasos supraaórticos.